Hallazgos:
Arbol traqueobronquial principal permeable. Grandes vasos mediastínicos de trayecto y calibre normal. Algunas placas de ateromatosis en arco aórtico. Pulmones adecuadamente insuflados sin imágenes de condensación. No se observan linfonodos mediastínicos aumentados de tamaño. No se observa derrame pleural ni neumotórax. Corazón de tamaño normal. No se observa derrame pericárdico.

Impresión:
Sin signos de diseminación intratoracica de su enfermedad de base.